Hallazgos: Tráquea y bronquios principales permeables, de calibre conservado. Patrón reticular intralobulillar bilateral, de predominio periférico y basal, asociado a escaso vidrio esmerilado y bronquiolectasias por tracción. Nódulo sólido de contorno lobulado, de 28 mm, en segmento inferior de la língula, que contacta la pleura mediastínica en un área de 22 x 15 mm. Se observa además un nódulo de 7 mm en el segmento basal antero-medial del LII. Adenopatías hiliares izquierdas de hasta 15 mm, subcarinal de 21 x 43 mm, paratraqueales de hasta 6 mm, y cervical inferior izquierda de 10 mm. Grandes vasos mediastínicos de calibre conservado. Calcificaciones parietales aórticas y coronarias. Corazón de tamaño normal. No se observa derrame pleural. Estructura ósea sin hallazgos significativos. Quiste renal derecho de 83 mm.
Impresión diagnóstica: Nódulo pulmonar izquierdo de aspecto neoplásico, asociado a adenopatías hiliares ipsilaterales y subcarinales. Probable adenopatía cervical inferior izquierda. Signos de enfermedad pulmonar difusa con elementos de fibrosis, que probablemente corresponde a neumonía intersticial usual (UIP) o neumonía intersticial no específica variedad fibrosa (NSIP). Ateromatosis aórtica y coronaria.